DESCRIPCIÓN DE HALLAZGOS: Tráquea y bronquios de calibre normal, permeables. Nódulos pulmonares sólidos bilaterales, bien definidos, de distribución al azar y que miden hasta 6 mm. A modo ejemplo en lóbulo superior derecho (imagen 70), en lóbulo superior izquierdo (imágenes 85, 94, 120, 187), en lóbulo medio (imagen 209) y en lóbulo inferior derecho (imágenes 141, 158, 173) Leve derrame pleural bilateral, con atelectasias pasivas bibasales en ambos lóbulos inferiores. Trazas enfisema pulmonar. No se identifican focos de condensación. Corazón de tamaño normal. Arteria pulmonar de calibre conservado. Aorta de calibre y trayecto normales, con placas de ateroma calcificadas. Linfonodos mediastínicos menores de 10 mm. Múltiples lesiones óseas blásticas que comprometen cuerpos vertebrales dorsolumbares, esternón y múltiples arcos costales. En particular la lesión en relación al cuarto arco costal derecho se asocia tejido de partes blandas. Fractura con aplastamiento de cuerpos vertebrales T7, T8, T9 y T12, algunas con leve compromiso muro posterior. Fractura en cuerpo del esternón y múltiples arcos costales bilaterales.
IMPRESIÓN: Numerosos nódulos pulmonares bilaterales, que dado hallazgos pudieran ser de origen secundario. Múltiples lesiones óseas en esqueleto torácico axial y periférico con las características de metástasis. Fractura en cuerpos vertebrales dosrsolumbares, arcos costales derechos y esternón. Trazas de enfisema pulmonar. Leve derrame pleural bilateral. Ateromatosis aórtica leve.